INFORME DE TC DE TÓRAX

HALLAZGOS:
Examen limitado por acentuado artefacto de movimiento respiratorio. Vía aérea principal permeable. No se observa focos de condensación ni nódulos pulmonares de aspecto sospechoso. Vidrio esmerilado bilateral de predominio basal, posiblemente hipoventilatorio. Superficie pleural lisa, sin derrame. Grandes vasos mediastínicos permeables. Dilatación de la aorta ascendente hasta 42 mm, también está dilatado el arco y la aorta ascendente proximal. La aorta presenta escasas placas de ateroma parcialmente calcificadas parietales, no se observa placas de superficie vulnerable. Corazón aumentado de tamaño, por crecimiento de las cámaras izquierdas. Calcificaciones en el plano valvular aórtico. No se observa derrame pericárdico. No se identifica adenopatías. Pequeños nódulos hipodensos tiroideos bilaterales. Esqueleto torácico sin lesiones destructivas. Hemangiomas en cuerpos vertebrales dorsales inferiores.

IMPRESIÓN:
Dilatación de aorta ascendente. Mínima ateromatosis aórtica. Cardiomegalia. Pequeños nódulos tiroideos.